Informe de TC de tórax

Hallazgos:
Vía aérea principal permeable. Atelectasia de gran parte del lóbulo medio y lóbulo inferior derecho. Cambios post pleurodesis a derecha, con engrosamiento pleural difuso, nodular hacia anterior, imágenes hiperdensas y leve derrame. Leve no se observa derrame pleural ni engrosamientos pleurales a izquierda. No se observa focos de condensación ni nódulos pulmonares en las porciones valorables del parénquima pulmonar. Grandes vasos mediastínicos permeables y de calibre conservado. Corazón de tamaño normal. No se observa derrame pericárdico. Adenopatías paracardíacas derechas de hasta 14 mm, de menor tamaño (previo 17 mm). Esqueleto torácico sin lesiones infiltrativas.

Impresión:
Leve derrame y cambios post pleurodesis a derecha. Adenopatías paracardíacas derechas, de leve menor tamaño.